HALLAZGOS:
Vía aérea principal permeable. No han aparecido imágenes de condensación ni nódulos sospechosos. Superficies pleurales y pericárdica sin alteraciones. Corazón de tamaño conservado. Grandes vasos mediastínicos de calibre y trayecto normal. No han aparecido linfonodos mediastínicos mayores de 10 mm. Aumento de tamaño del nódulo hipodenso tiroideo izquierdo, actualmente mide 13 mm. No han aparecido otras lesiones óseas agresivas. Cambios postquirúrgicos en T11, sin diferencias significativas con estudio previo.

IMPRESIÓN:
Examen sin aparición de implantes secundarios de primario conocido. Aumento de tamaño del nódulo tiroideo izquierdo.